TC de tórax

Hallazgos:
Examen técnicamente adecuado, con buena opacificación de la arteria pulmonar y sus ramas. No se observan defectos de llene en el árbol arterial pulmonar compatibles con trombos. Tronco de la arteria pulmonar de 25 mm de diámetro. Relación VD/VI < 1. Ambos valores en rango normal. Grandes vasos mediastínicos sin alteraciones. No se observan linfonodos mediastínicos aumentados de tamaño. Árbol traqueo-bronquial principal permeable. Pulmones hipoinsuflados, con focos de condensación bibasales. También se identifican bandas atelectásicas en el lóbulo medio y en língula. . Leve a moderado derrame pleural bilateral. Corazón de tamaño normal. No se observa derrame pericárdico. Catéter venoso central con extremo distal en VCS. Sonda enteral avanzada hacia estómago. En cortes abdominales se identifica líquido libre intraabdominal perihepático y periesplénico.

Impresión:
Examen sin evidencias de tromboembolismo pulmonar. Leve a moderado derrame pleural bilateral, asociado a focos de condensación bibasales, de mayor cuantía respecto a AngioTC previo del 01.05.2013. Líquido libre intraabdominal